Hallazgos: Vía aérea principal permeable. No se observan focos de condensación. Múltiples nódulos y masas pulmonares sólidos, la de mayor tamaño ubicada en el lóbulo inferior izquierdo, de aproximadamente 40 mm. No se observa derrame pleural. Grandes vasos mediastínicos de calibre conservado, con algunas placas de ateroma parietales aórticas. Corazón de tamaño normal. Linfonodos mediastínicos de tamaño normal.
Impresión diagnóstica: Nódulos y masas pulmonares bilaterales compatibles con implantes secundarios. Ateromatosis cálcica aórtica leve.